TOMOGRAFÍA COMPUTADA DE TÓRAX

HALLAZGOS:
Adquisición en espiración. Vía aérea principal permeable. Atelectasia parcial del lóbulo inferior derecho y del segmento medial del lóbulo medio. Atelectasias en banda basales izquierdas. Leve engrosamiento septal liso pulmonar bilateral. Ha aparecido derrame pleural derecho loculado, sin engrosamiento ni realce de las hojas pleurales, el lóculo de mayor tamaño basal supradiafragmático de 35 mm de espesor. Líquido laminar pleural izquierdo. Grandes vasos mediastínicos permeables y de calibre normal. Corazón de tamaño normal. Leve cantidad líquido pericárdico, con leve realce del pericardio. Moderada cantidad líquido y gas en el mediastino anterior, mayor que en examen previo, destaca una colección líquida con burbujas paracardíaca derecha que mide aproximadamente 57 x 15 mm, impresiona conectada con un pequeño bolsillo de líquido paracardíaco derecho que contacta el pericardio. Pequeñas adenopatías mediastínicas paratraqueales superiores e inferiores derechas, subaórtica e hiliares derechas de hasta 11 mm. Catéter central derecho con extremo en vena cava superior. Sin lesiones óseas de carácter agresivo. Defecto óseo escapular derecho corticado con una imagen densa adyacente a la superficie cortical. Moderado enfisema partes blandas cervical inferior. Aumento de volumen y densidad de las partes blandas de las porciones visibles del espacio prevertebral cervical inferior, con algunas burbujas de gas. Quiste de aspecto simple renal izquierdo de aproximadamente 42 mm.

IMPRESIÓN:
Hallazgos compatibles con mediastinitis descendente anterior, complicada con colección paracardíaca derecha, derrame pleural derecho moderado loculado y leve derrame pericárdico. Pequeñas adenopatías mediastínicas e hiliares derechas. Líquido laminar pleural izquierdo.